Informe de TC de tórax

Hallazgos:
Examen limitado por artefacto de movimiento Traquea y bronquios principales permeables. Pulmón izquierdo disminuido de tamaño con signos de lobectomía del lóbulo superior izquierdo. En la zona de la ventana aorta pulmonar se aprecia lesión de aspecto infiltrativoide 4.3x2.2cm que invade la arteria pulmonar izquierda y rodea el bronquio fuente izquierdo sin comprometer la carina. No se observa linfonodos mediastínicos aumentados de tamaño. Calcificaciones en arco aortico No se observa derrame pleural. Corazón de tamaño normal.

Impresión:
Lesión de aspecto neoplásico en la ventana aorto pulmonar con invasion de la rama izquierda de la arteria pulmonar. Lobectomía superior izquierda.